TOMOGRAFÍA COMPUTADA DE TÓRAX
DESCRIPCIÓN DE HALLAZGOS: Se obtiene adecuado contraste de la arteria pulmonar. Presenta un diámetro de 3.4 cm previo a su bifurcación. No se observan defectos de llene ni tampoco en sus ramas segmentarias ni subsegmentarias, sugerentes de TEP. Silueta cardíaca aumentada de tamaño, en forma global, con adecuada relación ventrículo derecho / ventrículo izquierdo. Aorta de trayecto y calibre habitual. Presenta múltiples placas de ateroma cálcico. Árbol traqueo bronquial permeable, con calcificaciones parietales de tronco principal y sus ramas. No se observan linfonodos mediastínicos aumentados de tamaño ni en número. No se observan áreas de condensación parenquimatosa ni nódulos pulmonares.
IMPRESIÓN: Examen negativo para TEP. Cardiomegalia. Ateromatosis cálcica de aorta torácica. Calcificaciones traqueobronquiales.